Descripción de hallazgos: Se logra contraste suficiente a nivel de arteria pulmonar y ramas segmentarias. No se observan defectos de llene sugerentes de trombos. Arteria pulmonar a nivel de la bifurcación de calibre normal. Mide 23 mm. Cámaras cardiacas de tamaño normal, sin desviación de septo y con relación VD/VI menor a 1. Árbol tráqueo-bronquial principal permeable. Grandes vasos mediastínicos de trayecto y calibre normal. Pulmones sin imágenes de condensación. Atelectasia periferica en segmentos basales de LID. Nódulo solido periferico de 5 mm en segmento lateral de lóbulo medio. No se observa linfonodos mediastínicos aumentados de tamaño. En abdomen se observa quistes renales bilaterales y apéndice ascendente de morfología normal, con su extremo distal entre el riñón y el hígado. Signos de daño hepático crónico.
Impresión: Examen negativo para tromboembolismo pulmonar o aorta aguda. Pequeño nódulo pulmonar de naturaleza indeterminada.